HALLAZGOS:
Examen técnicamente adecuado, con buena opacificación de la arteria pulmonar y sus ramas. No se observan defectos de llene en el árbol arterial pulmonar compatibles con trombos. Tronco de la arteria pulmonar de 26 mm de diámetro. Cámaras cardiacas de tamaño conservado, con relación VD/VI < 1. Grandes vasos mediastínicos sin alteraciones. Ateromatosis aórtica y vasos supraaórticos. No se observan linfonodos mediastínicos aumentados de tamaño. Superficies pleurales y pericardio sin alteraciones. Árbol traqueo-bronquial principal permeable. Mínimo derrame pleural izquierdo que determina leve atelectasia pasiva los segmentos basales del lóbulo inferior izquierdo. Granuloma calcificado en segmento apical posterior del lóbulo superior izquierdo de 4 mm (imagen 118). No observo foco de condensación, masas ni neumotórax. Esqueleto torácico sin lesiones. De degenerativos de columna vertebral. Catéter venoso central derecho con extremo distal en aurícula derecha.

IMPRESIÓN DIAGNÓSTICA:
Examen sin evidencias de tromboembolismo pulmonar. Leve derrame pleural basal izquierdo que determina leve atelectasia pasiva del lóbulo inferior izquierdo.